TC de tórax

Hallazgos:
Tráquea y bronquios principales permeables. En el parénquima pulmonar no se reconoce focos de condensación, nódulos ni signos de compromiso intersticial. Mediastino libre de adenopatias o masas. Corazón y grandes vasos de calibre y trayecto normales. Estructura ósea sin alteraciones sospechosas.

Impresión:
Examen normal.